TC de tórax
Hallazgos: Artefacto de movimiento y respiración del paciente Árbol traqueo-bronquial principal permeable. Pulmones hipo insuflados.. En el segmento basal lateral del LID se identifica una imagen nodular pulmonar con un centro hipodenso y con pequeña burbuja aérea que mide 38 x 30 mm. Finas bandas atelectásicas lineales basales derechas Focos de vidrio esmerilado en el LID. Derrame pleural derecho de leve a moderada cuantía asociada a atelectasia pasiva en el LID Bandas atelectásicas en el lóbulo medio y en ambos lóbulos inferiores Corazón de tamaño normal. Placa ateroma calcificada en arteras coronarias Grandes vasos mediastínicos de trayecto y calibre normales. No se observan linfonodos mediastínicos aumentados de tamaño. Esqueleto torácico sin lesiones traumáticas ni infiltrativas evidentes.
Impresión: Lesión nodular pulmonar en LID con cavitación central que podría corresponder a pequeño absceso. Se sugiere controlar y eventualmente caracterizar con estudio histológico Derrame pleural de leve a moderada cuantía a derecha asociado a atelectasia pasivas del LID.